Informe de TC de tórax
Descripción de hallazgos: Árbol traqueo-bronquial principal permeable. Pulmones adecuadamente insuflados, sin imágenes de condensación. Se identifica nódulo de 5 mm redondeado (imagen 157), de bordes bien definidos, en el segmento superior del LID, con calcificación central, sin cambios significativos. Se observa un segundo nódulo perivascular de 5 mm en el segmento posterior basal del LII (imagen 210) y un tercer nódulo en la porción más caudal del mismo segmento ovalado de 5 mm, sin cambios. Se identifican otros nódulos pequeños subpleurales y pericisurales, sin cambios respecto a estudio anterior. Enfisema paraseptal leve, sin evidencias de progresión. Atelectasias subsegmentarias de la língula inferior y basal posterior del LID, sin cambios. Corazón de tamaño normal. Pericardio sin alteraciones Grandes vasos mediastínicos de trayecto y calibre normales. Calcificaciones parietales de la aorta. No se observa linfonodos mediastínicos aumentados de tamaño. Cambios degenerativos de la columna dorsal, con osteofitos marginales. No se observa lesiones destructivas óseas. Nódulos tiroideos derechos calcificados.
Impresión diagnóstica: Nódulos pulmonares bilaterales sin cambios significativos. Enfisema paraseptal leve. Ateromatosis aórtica. Nódulos tiroideos derechos.